Hallazgos: Cámaras cardiacas de tamaño normal. Tronco de la arteria pulmonar, ramas principales, lobares, segmentarias y subsegmentarias permeables. El tronco mide 17 mm de diámetro. Aorta, vena cava superior y rama supraaórticas permeables, de calibre normal. No se observa derrame pericárdico. No se identifican adenopatías mediastínicas o hiliares. Tráquea y vía aérea principal permeable. No se observan focos de condensación pulmonar. No hay signos de derrame pleural o neumotórax.
Impresión: Examen sin hallazgos de significado patológico.